INFORME DE TC DE TÓRAX
DESCRIPCIÓN DE HALLAZGOS: Adecuado contraste de arteria pulmonar y sus ramas principales. No se observa defectos de llene sugerentes de trombos. En las ramas proximales del pulmón derecho se observa algunas imágenes lineales que impresionan dadas por incurvación de los vasos en relación a cambios quirúrgicos en el hilio. Tronco de la arteria pulmonar de calibre normal. Cámaras cardíacas de tamaño conservado, con relación VD/ VI menor de 1. Aorta de calibre normal. No se observa adenopatías mediastínicas ni hiliares. Derrame pleural izquierdo leve. Vía aérea principal permeable. Lobectomía derecha. No se observa focos de condensación. No se observa nódulos pulmonares sospechosos. Esqueleto torácico sin lesiones destructivas.
IMPRESIÓN: Sin evidencias de tromboembolismo pulmonar. Derrame pleural derecho leve.